Descripción de hallazgos:
Artefacto por movimiento respiratorio en las bases, que disminuye la calidad de la imagen. Tráquea y bronquios principales permeables. Leve disminución de calibre del bronquio para el lóbulo inferior izquierdo secundario a compresión extrínseca por adenopatías hiliares. Secreciones en los bronquios segmentarios del lóbulo inferior izquierdo. No se observa condensaciones parenquimatosas. Ha aumentado de tamaño el nódulo pulmonar a nivel de la bifurcación del bronquio del segmento basal posterior del lóbulo inferior izquierdo, mide 20 mm y media de 14 mm (imagen 192). El nódulo del segmento lateral del lóbulo inferior izquierdo mide 4 mm, sin cambios significativos. Nódulo de 3 mm en el segmento apicoposterior de lóbulo superior izquierdo (imagen 63), no evidente en estudio previo. Pequeños imágenes densas en el segmento lateral del lóbulo inferior izquierdo. Pleuras y pericardio sin alteraciones. Corazón de tamaño normal. Grandes vasos mediastínicos de calibre normal. Arteria subclavia derecha aberrante, como variante anatómica. Adenopatías hiliares izquierdas de de 15 mm, algunas necróticas, de mayor tamaño. No se observa otros linfonodos mayores a 10 mm en su eje menor. No se observa lesiones óseas destructivas. Tiroides pequeña, con nódulos y calcificaciones. Nódulo vascularizado de 11 mm en la mama derecha, de significativo mayor tamaño que en examen previo (medía 8 mm).

Impresión:
Aumento de tamaño del nódulo pulmonar del segmento basal posterior del LII, de las adenopatías hiliares izquierdas y de un nódulo mamario derecho. Ha aparecido pequeño nódulo en el segmento apicoposterior del lóbulo superior izquierdo. Resto sin cambios significativos.